HALLAZGOS:
Árbol traqueobronquial principal permeable. Los nódulos pulmonares del LM, mantienen su tamaño de 4-5 mm sin cambios (imagen 186, 199 y 257). El otro nódulo de similares características en segmento basal lateral del LID, estable, (imagen 303). En el LII el nódulo de 5 mm de diámetro (imagen 304) y los 2 nódulos subpleurales (imagen 198 y 320), no presentan cambios. No han aparecido otros nódulos. Superficies pleurales y pericardio sin alteraciones. Corazón de tamaño normal. Grandes vasos mediastínicos de trayecto y calibre normales. No se observa linfonodos mediastínicos aumentados de tamaño. No se aprecia lesiones óseas traumáticas ni destructivas. Pequeño nódulo hipodenso tiroideo izquierdo.

IMPRESIÓN:
Nódulos pulmonares descritos, sin cambios. Pequeño nódulo tiroideo izquierdo.